TC DE TÓRAX
HALLAZGOS: Árbol traqueo-bronquial principal permeable. Tráquea con configuración en "vaina de sable". No es observa imágenes de condensación ni nódulos sospechosos mayores de 6 mm. Derrame pleural laminar bilateral y a atelectasias subsegmentarias en los segmentos posteriores. Pericardio sin alteraciones. Corazón de tamaño normal. Calcificaciones en arterias coronarias Grandes vasos mediastínicos de trayecto y calibre habituales. calcificaciones parietales en aorta y troncos supraaórticos. No se observan linfonodos mediastínicos aumentados de tamaño. Esqueleto torácico sin lesiones infiltrativas evidentes. Signos de hiperostosis esquelética idiopática difusa en cuerpos vertebrales evaluables.
IMPRESIÓN: Tráquea con configuración en "vaina de sable", que puede estar el contexto de EPOC. Derrame pleural laminar bilateral. Ateromatosis cálcica aorto-coronaria y de vasos supraaórticos.